TC de tórax

Descripción de hallazgos:
Catéter venoso central derecho con reservorio subcutáneo, con extremo distal en vena cava superior. Tráquea y bronquios principales permeables. No se observa focos de condensación. Nódulo sólido subpleural de 5 mm en el segmento basal posterior del lóbulo inferior derecho (imagen 155), sin cambios, posiblemente linfonodo intrapulmonar. No se aprecia derrame pleural. Corazón de tamaño normal. No se observa derrame pericárdico. Vasos mediastínicos de trayecto y calibre normal. No se observa linfonodos mediastínicos ni hiliares aumentados de tamaño. Esqueleto torácico sin lesiones óseas infiltrativas. Pequeños nódulos tiroideos bilaterales hipodensos.

Impresión:
Control de cáncer gástrico, sin evidencias de diseminación. Nódulos tiroideos.